TC DE TÓRAX
HALLAZGOS: Examen técnicamente limitado por artefacto de movimiento. Pulmones disminuidos de volumen. Condensación del segmento basal posterior y lateral del lóbulo inferior derecho y del lóbulo inferior izquierdo. Bandas atelectásicas lineales en la língula. Moderado a severo derrame pleural izquierdo y moderado a derecha. Corazón aumentado de tamaño. Leve derrame pericárdico. Stent en arterias coronarias. Electrodos epipericárdicos. Grandes vasos mediastínicos de trayecto conservado. La aorta ascendente mide 34 mm y la descendente 25 mm con algunas placas ateromatosas calcificadas en el arco aórtico. Tronco de la arteria pulmonar de calibre normal. No se observan linfonodos mediastínicos aumentados de tamaño. Ubicado en mediastino anterior, en área prevascular se observa una colección líquida, de bordes mal definidos, que mide 40 x 31 x 35 mm con 15 UH de densidad, de aspecto postquirúrgico. Catéter venoso central en vena yugular derecha con extremo distal en vena cava superior. Alambres de esternotomía continuos, no desplazados. En cortes abdominales se observa un hígado disminuido de tamaño con bordes nodulares y aspecto heterogéneo, asociado a leve cantidad de líquido peritoneal, sugerentes de daño hepático crónico.
IMPRESIÓN DIAGNÓSTICA: Moderado a severo derrame pleural bilateral mayor a izquierda. Condensación y atelectasia de ambos lóbulos inferiores. Cambios postquirúrgicos en mediastino anterior. Cardiomegalia.